TC DE TÓRAX
DESCRIPCIÓN DE HALLAZGOS: Opacidades lineales subpleurales bilaterales, de contornos irregulares compatibles con enfermedad intersticial difusa. Esta se distribuye en ambos campos pulmonares y es de similar característica en los segmentos analizados con leve predominio de las alteraciones en las regiones media y superiores de ambos campos pulmonares. Se asocian a leve aumento de densidad en vidrio esmerilado en las mismas zonas de reticulado visible. No se visualizan nódulos pulmonares. Dilatación bronquial periférica en relación a los focos de alteración del parénquima. En el segmento anterior del lóbulo superior derecho se observan bronquiectasias cilíndrias y varicosas. Superficies pleurales normales. La aorta ascendente mide 33 mm y la aorta descendente 29 mm. La arteria pulmonar principal mide 29 mm. Corazón de tamaño normal. Placas de calcio en aorta, arterias coronarias y anillo de la válvula mitral. Pericardio normal. Linfonodos mediastínicos menores de 10 mm, algunos de ellos calcificados. Hernia hiatal por deslizamiento.
IMPRESIÓN DIAGNÓSTICA: Signos de enfermedad pulmonar sin características típicas de neumonía intersticial usual. Podría corresponder a una neumonía intersticial no específica o una fibrosis secundaria (neumonitis por hipesensibilidad). Bronquiectasias en el lóbulo superior derecho. Ateroesclerosis aórtica y de arterias coronarias. Hernia hiatal por deslizamiento.